DESCRIPCIÓN DE HALLAZGOS:
Árbol traqueo-bronquial principal permeable. Pulmones adecuadamente insuflados, sin imágenes de condensación. Nódulos sólidos de 10 mm y 12 mm en segmento posterior del lóbulo superior derecho sin cambios significativos (imágenes 116 y 128). Nódulo sólido de 12.5 mm (imagen 190) en segmento basal posterior derecho, sin cambios. Nódulo en segmento basal posterior derecho (imagen216), mide 10 mm (antes 9 mm). Nódulo del segmento basal lateral izquierdo, sin cambios significativos ((imagen 295). No se identifican nuevos nódulos ni cambios significativos en los restantes nódulos pulmonares. Superficies pleurales y pericardio sin alteraciones. Corazón de tamaño normal. Grandes vasos mediastínicos de trayecto normal. Tronco de la arteria pulmonar mide 29 mm, sin cambios. Ateromatosis calcificada aórtica. Reservorio en región pectoral izquierda con catéter con extremo distal en tronco venoso braquiocefálico. No se observan lesiones óseas de aspecto agresivo.

IMPRESIÓN:
Nódulos pulmonares sin cambios significativos al comparar con estudio previo.